Hallazgos: Aorta torácica de trayecto conservado en todos sus segmentos. Medidas de la aorta: Segmento Medida (mm) Aorta ascendente 30 mm. Arco aórtico pre tronco arterial braquicefalico 29 mm Diametro lumen stent 15 mm Aorta post stent 34 mm Aorta descendente distal 24 mm Arterias mamarias internas e intercostales post stent se observan menos dilatadas respecto a examen previo. Tronco de la arteria pulmonar de 24 mm de diámetro. Corazón de tamaño normal. Linfonodos mediastínicos de tamaño normal. Superficies pleurales y pericardio sin alteraciones. Árbol traqueo-bronquial principal permeable. Pulmones adecuadamente insuflados, sin imágenes de condensación. Esqueleto torácico sin lesiones.
Impresión diagnóstica: Coartación aórtica reparada con stent a nivel del istmo, asociado a dilatación de arterias mamarias e intercostales de menor cuantía comparado a examen previo. Dilatación de aorta descendente post stent.